Informe de TC de tórax

Hallazgos:
Examen limitado por artefacto de movimiento respiratorio. Árbol traqueo-bronquial principal permeable. Con respecto a estudio previo existe un mayor grado de insuflación pulmonar, con resolución parcial de la atelectasias de lóbulos inferiores. No se observa opacidades pulmonares nuevas. Se han hecho evidentes pequeños quistes subpleurales en la región posterior del lóbulo inferior derecho. No hay derrame pleural ni neumotórax. Corazón levemente aumentado de tamaño, sin cambios. Pericardio fino. Grandes vasos mediastínicos de trayecto normales. Aorta ascendente y tronco arterial pulmonar, sin cambios. No se observan linfonodos mediastínicos aumentados de tamaño. Vía venosa subclavia derecha con extremo distal en vena cava superior. Sonda enteral avanzada hacia abdomen No se observan lesiones traumáticas ni infiltrativas en el esqueleto torácico

Impresión:
Resolución parcial de atelectasia y condensación de lóbulos inferiores.